TOMOGRAFÍA COMPUTADA DE TÓRAX

DESCRIPCIÓN DE HALLAZGOS:
Tráquea y bronquios principales permeables. No se observa imágenes de condensación. La opacidad nodular en vidrio esmerilado del segmento anterior del LSD de 12 mm descrita en examen previo, no presenta variaciones respecto a tamaño pero en examen actual se observa de leve mayor densidad. Además ha aparecido una segunda opacidad nodular en vidrio esmerilado de 11 mm adyacente al anterior nódulo. También ha aparecido una opacidad pulmonar focal en el segmento apical del lóbulo superior derecho, adyacente a la vena cava superior, de aproximadamente 27 mm. Ya no son evidentes algunas opacidades en vidrio esmerilado de la língula y el segmento basal posterior del lóbulo inferior izquierdo, pero ha aparecido otras opacidad en vidrio esmerilado en el segmento apicoposterior del lóbulo superior izquierdo (imagen 54) y en la base. Pequeños nódulos pulmonares derechos de hasta 2 mm, sin cambios (imagen 83, 91) No se observa derrame pleural ni neumotórax. Grandes vasos mediastínicos de trayecto y calibre conservados. Corazón de tamaño normal. Calcificaciones en arterias coronarias. No se observan linfonodos mediastínicos aumentados de tamaño. Linfonodos paratraqueales superiores izquierdos sin cambios.

IMPRESIÓN DIAGNÓSTICA:
Nódulo en vidrio esmerilado del lóbulo superior derecho de leve mayor densidad. Opacidad pulmonar focal y nódulo en vidrio esmerilado en el LSD de reciente aparición, que puede ser de origen inflamatorio y se sugiere controlar en 3 meses. Resto de los pequeños nódulos pulmonares derechos benignos, sin cambios (por 2 años). Ateromatosis coronaria.